Informe de TC de tórax

Hallazgos:
Tráquea permeable. Contenido hipodenso en bronquio fuente derecho y bronquios del lóbulo inferior derecho. Focos de condensación bibasales y en el segmento posterior del lóbulo superior derecho, este último algo hipodenso. Pequeño foco de relleno alveolar lingular. Derrame pleural laminar izquierdo. Grandes vasos mediastínicos permeables, con calcificaciones parietales aórticas. Linfonodos mediastínicos de tamaño normal. Esqueleto torácico sin lesiones destructivas. Fractura con signos de consolidación del 12º arco costal derecho. Hipercifosis dorsal.

Impresión:
Focos de condensación bibasales y enla región posterior de los lóbulos superiores, considerar aspiración. Derrame pleural laminar izquierdo. Ateromatosis aórtica.